Tomografía computada de tórax
Hallazgos: Tráquea y bronquios centrales permeables. Múltiples nódulos pulmonares bilaterales, los de mayor tamaño corresponden a un nódulo de 7 mm del segmento posterior del lóbulo superior derecho, uno de 7 mm subpleural en el segmento lingular superior, otro de 6 mm en el segmento medial del lóbulo medio, y de 5 mm en segmento basal anterior del lóbulo inferior derecho, y nódulo de 8 mm en el segmento lateral del lóbulo medio. Aorta y arteria pulmonar de calibre normal con escasas calcificaciones aórticas y coronarias. Leve engrosamiento de la pared del esófago en el tercio distal. Corazón de tamaño normal. No observo derrames pleural ni pericárdico. En ventana ósea no se observa lesiones sospechosas. La tiroides muestra un nódulo calcificado en el lóbulo derecho.
Impresión: Múltiples nódulos pulmonares que plantean como primera posibilidad diagnóstica implantes neoplásicos hematógenos. Nódulo pulmonar tiroideo calcificado.